TOMOGRAFÍA COMPUTADA DE TÓRAX

HALLAZGOS:
Árbol traqueo bronquial principal de calibre conservado y permeable. No se observan imágenes de condensación ni masas pulmonares. No hay derrame pleural ni neumotórax. Aorta torácica, tronco arteria pulmonar y troncos arteriales supra aórticos de calibre conservado y permeables. Corazón de tamaño normal sin derrame pericárdico. No hay adenopatías mediastínicas. Nódulo tiroideo izquierdo con calcificaciones.

IMPRESIÓN DIAGNÓSTICA:
Examen sin hallazgos de significado patológico significativo.